Hallazgos:
Traquea y bronquios principales y de calibre normal. Granuloma calcificado en el lóbulo superior derecho. No se observan nódulos pulmonares sugerentes de metástasis. Superficies pleurales normales. Grandes vasos de configuración y calibre normal. Corazón de tamaño normal. Linfonodos hiliares y mediastínicos sin alteraciones. Bocio principalmente dependiente del lóbulo derecho.

Impresión:
Examen sin evidencias de diseminación secundaria intra torácica. Bocio.